DESCRIPCIÓN DE HALLAZGOS: Árbol traqueobronquial principal permeable. Pequeño engrosamiento focal parietal traqueal izquierdo de 3 mm a nivel de C7-T1. Pulmones adecuadamente insuflados. No se observan focos de condensación ni nódulos sospechosos. Pequeñas atelectasis subsegmentarias de la língula. Superficies pleurales y pericardio sin alteraciones. Corazón aumentado de tamaño. Grandes vasos mediastínicos de trayecto y calibre normales. Placas de ateroma en la pared aórtica y origen de troncos supraaórticos. No se observan linfonodos mediastínicos aumentado de tamaño. Cambios quirúrgicos en la mama izquierda. Calcificaciones mamarias izquierdas la mayor de ellas de 30 mm. Engrosamiento del plano cutáneo. Esqueleto torácico sin lesiones traumáticas ni destructivas. Cambios degenerativos de la columna dorsal. Pequeño foco esclerótico de la cabeza humeral izquierda. Signos de daño hepático crónico e hipertensión portal. Lesión lipomatosa en la cola de páncreas. Quiste renal derecho.
IMPRESIÓN: Sin evidencia de diseminación torácica. Mínimo engrosamiento parietal traqueal inespecífico. Ateromatosis aórtica y de troncos supraaórticos Calcificaciones mamarias izquierdas.